Descripción de hallazgos: Tráquea y bronquios principales permeables. Pulmones adecuadamente insuflados. Múltiples focos de opacidad en vidrio esmerilado bilaterales, de predominio periférico y que compromete a todos los segmentos pulmonares asociadas a engrosamiento septal lo que le da una apariencia en empedrado. No se observan focos de condensación. No se identifican neumotórax ni nódulos pulmonares. No se observa derrame pleural ni pericárdico. Corazón de tamaño normal. Grandes vasos mediastínicos de calibre conservado. Ateromatosis aórtica y de los vasos supraaórticos. No se identifican linfonodos mediastínicos aumentados de tamaño. Cambios degenerativos de columna cervical y dorsal.
Impresión: Los hallazgos descritos son altamente sugerentes de neumonía por COVID-19. Ateromatosis aórtica de vasos supraaórticos. Cambios degenerativos cervicales y dorsales.